Tomografía computada de tórax
Hallazgos: Persiste hematoma mural aórtico desde el nivel inmediatamente distal a la emergencia de la arteria subclavia izquierda hasta la aorta abdominal, similar en extensión. Los acúmulos sanguíneos intramurales del hematoma tampoco han variado significativamente. La aorta alcanza un diámetro máximo de 42 mm el segmento descendente proximal y en el espesor máximo del hematoma es de 15 mm, en la aorta descendente, a la altura de la arteria pulmonar izquierda, ambos no han variado significativamente. Troncos supraaórticos permeables. Tronco arterial pulmonar permeable, así como sus ramas principales. Corazón con discreto aumento de tamaño de la aurícula izquierda y calcificación del anillo mitral, sin trombos intracavitarios. No ha aparecido derrame pericárdico. Aumento del derrame pleural bilateral, mayor a izquierda, aún de cuantía leve. Árbol traqueobronquial principal permeable. No han aparecido focos de condensación. Atelectasias subsegmentarias bilaterales. Catéter central periférico derecho con extremo distal en vena cava superior. Resto del estudio nuevos hallazgos relevantes que consignar.
Impresión: Hematoma intramural aórtico Stanford B, según lo descrito, sin variaciones significativas. Leve aumento del derrame pleural bilateral. Resto sin cambios.